Informe de TC de tórax

Hallazgos:
Estructuras vasculares mediastínicas sin alteraciones. No se observa linfonodos mediastínicos aumentados de tamaño. Cámaras cardíacas de tamaño normal. Insuflación pulmonar adecuada. No se observa nódulos pulmonares.

Impresión:
Examen sin hallazgos patológicos significativos.